DESCRIPCIÓN DE HALLAZGOS: Tubo de traqueostomía con su extremo distal con leve inclinación izquierda. Sonda enteral con su extremo distal en la segunda porción del duodeno. Con respecto a tomografía previa del 07/01/2011 se observa disminución de los focos de condensación que comprometen principalmente ambos lóbulos inferiores y el lóbulo medio y língula en su periferia, y que se asocia a engrosamiento peribroncovascular y áreas en vidrio esmerilado. No han aparecido nuevos focos de condensación significativos. No se observa derrame pleural ni neumotórax. Corazón de tamaño normal. Aorta de trayecto y calibre habitual. No se observan adenopatías mediastínicas.
IMPRESIÓN: Hallazgos compatibles con neumonia criptogénica organizada en regresión.